Informe de TC de tórax

Hallazgos:
Árbol traqueo- bronquial principal permeable. No se observa imágenes de condensación. Nódulos pulmonares sólidos de hasta 4 mm, dos en el segmento basal posterior del lóbulo inferior izquierdo (imagen 198 y 247), otro en el segmento anterior del lóbulo superior izquierdo (imagen 98) y otro en el segmento posterior del lóbulo superior derecho (imagen 135), no presentan cambios respecto a estudio previo. Nódulo poligonal subpleural en el segmento basal posterior del lóbulo inferior izquierdo con aspecto de linfonodo, mide 6 mm. La pequeña opacidad en vidrio esmerilado mal definida adyacente a un nódulo pulmonar en el segmento basal posterior de lóbulo inferior izquierdo ya no es evidente. Superficies pleurales y pericardio sin alteraciones. Corazón de tamaño normal. Grandes vasos mediastínicos de calibre normal. No se observa linfonodos mediastínicos aumentados de tamaño. Esqueleto torácico sin lesiones infiltrativas.

Impresión diagnóstica:
Desaparición de la opacidad en vidrio esmerilado del lóbulo inferior izquierdo. Pequeños nódulos pulmonares bilaterales de naturaleza indeterminada, sin cambios.